Tomografía computada de tórax

Hallazgos:
Buena opacificación de la arteria pulmonar y sus ramas. Leve artefacto de movimiento respiratorio. No se observan defectos de llene en el árbol arterial pulmonar sugerentes con trombos. Tronco de la arteria pulmonar de 26 mm de diámetro. Cámaras cardiacas de tamaño conservado, con relación VD/VI < 1. Aorta de calibre normal. Linfonodos periesofágicos e hiliares bilaterales aumentados de tamaño hasta 10 mm en el hilio derecho. Superficies pleurales y pericardio sin alteraciones. Árbol traqueo-bronquial principal permeable. Pulmones sin imágenes de condensación. Opacidad en vidrio esmerilado en el lóbulo inferior derecho sugerentes de atelectasia y bandas atelectásicas bibasales y en lóbulo superior izquierdo. Nódulo sólido de 7 mm yuxtapleural en el segmento basal posterior del lóbulo inferior izquierdo. Nódulos calcificados menores a 4 mm en los lóbulos superior e inferior izquierdos, benignos. Áreas de enfisema centrolobulillar bilateral. Patrón de atenuación en mosaico pulmonar bilateral, con menor número de estructuras vasculares en las áreas de menor densidad. Espondilosis y cifosis dorsal pronunciada. Pequeñas hernias hiatal por deslizamiento y diafragmática posterior derecha con contenido adiposo.

Impresión:
Examen sin evidencias de tromboembolismo pulmonar. Adenopatías hiliares bilaterales y periesofágicas. Nódulo pulmonar izquierdo, de naturaleza indeterminada. Enfisema pulmonar. Patrón de atenuación en mosaico pulmonar, posiblemente en contexto de bronquiolitis constrictiva.